TC de tórax
Descripción de hallazgos: Árbol tráqueo-bronquial principal permeable. Enfisema paraseptal y centro-lobulillar leve a moderado con de predominio de lóbulos superiores. Compromiso pulmonar difuso caracterizado por vidrio esmerilado bilateral de distribución en parche, asociado a opacidades reticulares periféricas y engrosamiento septal, sin claro gradiente craneocaudal, sin focos de panalización. No se observa focos de condensación ni nódulos pulmonares sospechosos. Pequeño nódulo de 3,5 mm subpleural en el segmento lateral del lóbulo medio. Superficies pleurales y pericárdicas sin alteraciones. Corazón aumentado de tamaño, a expensas del VD, con una relación VD/ VI mayor de 1. Dilatación del tronco de la arteria pulmonar, que mide 33 mm. Ateromatosis aórtica y coronaria. Linfonodos mediastínicos aumentados de tamaño paratraqueales superiores e inferiores derechos, subcarinales e hiliares bilaterales de hasta 16 mm en el eje menor. Imágenes alargadas hiperdensas periesofágicas distales, que pueden corresponder a material del esclerosis. Esqueleto óseo dorsal sin lesiones traumáticas ni destructivas evidentes.
Impresión: Enfermedad pulmonar difusa con predominio de vidrio esmerilado, de patrón inconsistente con UIP. Enfisema pulmonar. Signos de hipertensión pulmonar. Adenopatías hiliares y mediastínicas. Ateromatosis aorto-coronaria.